TC de tórax
Descripción de hallazgos: Tráquea y bronquios principales permeables. Pequeños traqueoceles en el aspecto posterolateral derecho. Engrosamiento bronquial difuso. Imágenes cistoídeas enfisematosas aisladas. No se observan imágenes de condensación. No se identifican nódulos pulmonares mayores de 4 mm. Bandas atelectásicas bibasales, língula y lóbulo medio. Grandes vasos mediastínicos de trayecto y calibre normal. Mínimas placas ateromatosas calcificadas en la aorta. No se observa derrame pleural. Pericardio sin alteraciones. No se observa linfonodos mediastínicos aumentados de tamaño. Corazón de tamaño normal. Esqueleto torácico sin lesiones infiltrativas ni traumáticas evidentes.
Impresión: Mínimo enfisema pulmonar. Ateromatosis aórtica.